TC de tórax
Descripción de hallazgos: Árbol traqueo-bronquial principal permeable. Extenso derrame pleural izquierdo asociado a condensación y atelectasia pasiva casi global del lóbulo inferior ipsilateral adyacente. Derrame pleural laminar a derecha. Atelectasias subsegmentarias lingulares y del segmento anterior del lóbulo superior izquierdo. Mínimo foco de enfisema centrolobulillar en el lóbulo superior derecho. Derrame pericárdico moderado. Corazón de tamaño normal. Grandes vasos mediastínicos de trayecto y calibre normales. El tronco de la arteria pulmonar mide 21 mm. Ateromatosis cálcica aorto-coronaria y de vasos supra aórticos. No se observan linfonodos mediastínicos aumentados de tamaño. Cambios postquirúrgicos con anastomosis esofago-enteral. Esqueleto torácico sin lesiones sustitutivas.
Impresión: Extenso derrame pleural izquierdo y laminar a derecha. Condensación y atelectasia pasiva parcial del lóbulo inferior izquierdo y subsegmentarias del lóbulo superior ipsilateral. Leve derrame pericárdico. Ateromatosis aortocoronaria y de vasos supraaórticos.